Tomografía computada de tórax
Descripción de hallazgos: Vía aérea central permeable. Opacidades en vidrio esmerilado parcheadas, de distribución difusa en ambos campos pulmonares asociadas a algunas áreas con opacidades reticulares periféricas en lóbulo superior derecho y algunas pequeñas condensaciones lobulillares nodulares en ambos lóbulos superiores. No se observan nódulos mayores de 3 mm ni imágenes quísticas. No se observa derrame pleural. Grandes vasos mediastínicos de trayecto y calibre normal. Corazón de tamaño normal. No se observa linfonodos mediastínicos aumentados de tamaño.
Impresión: Examen sin signos que sugieran compromiso linfoproliferativo. Las opacidades descritas en el parénquima pulmonar impresionan corresponder a cuadro inflamatorio-infeccioso por germen oportunista.